TC de tórax
Hallazgos: Tráquea y bronquios principales permeables. Se mantiene engrosamiento de las paredes bronquiales de forma bilateral, con impactación mucosa y bronquiectasias cilíndricas y varicosas en la base derecha. Disminución de calibre del bronquio intermedio, a 3 mm, sin cambios. Enfisema panlobulillar en los lóbulos inferiores, sin cambios. Patrón en mosaico pulmonar bilateral con disminución de calibre de las estructuras vasculares. Han aumentado los nodulillos centrolobulillares y focos de relleno alveolar en el lóbulo superior derecho e inferior izquierdo. Opacidades pleuroparenquimatosas apicales derechas, estables. No se observa el nódulo del segmento basal anteromedial. Superficies pleurales sin alteraciones. Corazón de tamaño normal. Ha disminuido el derrame pericárdico, aunque persiste de moderada cuantía. Aorta de trayecto tortuoso, de calibre normal. Ateromatosis calcificada en aorta, vasos supraaórticos y vasos coronarios. Tronco de la arteria pulmonar mide 29 mm. No han aparecido linfonodos mediastínicos mayores de 10 mm. Esqueleto torácico sin lesiones óseas destructivas. Secuelas de fracturas costales derechas.
Impresión diagnóstica: Aumento del compromiso inflamatorio infeccioso del lóbulo superior derecho e inferior izquierdo. Bronquiectasias del LID y signos de bronquiolitis constrictiva bilateral. Moderado derrame pericárdico, de menor cuantía. Resto del estudios sin nuevos hallazgos de relevancia que consignar.